Descripción de hallazgos:
Tráquea y bronquios principales permeables, de calibre normal. Leve enfisema pulmonar. No se observan focos de condensación ni nódulos pulmonares sospechosos. Focos de vidrio esmerilado bilateral de distribución peribronquial y periférica que actualmente también ocupan segmentos de los lóbulos superiores. Adherencia pleurodiafragmática basal izquierda. No se observa derrame pleural. Grandes vasos de trayecto y calibre normal. Corazón de tamaño normal. Pericardio sin alteraciones. Linfonodos mediastínicos, hiliares y parietales normales.

Impresión diagnóstica:
Sin hallazgos sugerentes de diseminación secundaria. Opacidades en vidrio esmerilado bilateral posiblemente de origen inflamatorio. Dada la persistencia de este hallazgo se sugiere considerar en la etiología causas no infecciosas como microaspiración. Podría mencionarse también reacción adversa a medicamentos y menos probablemente enfermedades ocupacionales.